HALLAZGOS:
Tráquea y bronquios principales permeables. Atelectasia subsegmentaria basal posterior del lóbulo inferior izquierdo. No se visualizan focos de condensación, derrame pleural ni neumotórax. Corazón aumentado de tamaño sin signos de sobrecarga cardíaca derecha. No se visualizan adenopatías mesentéricas ni hiliares. Tronco de la arteria pulmonar de calibre normal, mide 28 mm. Mínima ateromatosis cálcica de la aorta. Esqueleto óseo torácico sin evidencia de fracturas ni lesiones óseas destructivas.

IMPRESIÓN DIAGNÓSTICA:
Atelectasia subsegmentaria basal posterior del lóbulo inferior izquierdo. Cardiomegalia global sin signos de sobrecarga derecha.